TC de tórax
Descripción de hallazgos: Árbol tráqueo-bronquial principal permeable. Tubo endotraqueal a 2.5 cm de la carina. Sonda enteral bien posicionada. Grandes vasos mediastínicos de trayecto y calibre normal. Leve derrame pleural bilateral, de predominio izquierdo asociado con atelectasias bibasales. Atelectasias subsegmentarias del lóbulo medio e língular. No se observa linfonodos mediastínicos aumentados de tamaño. Corazón de tamaño normal. Catéteres venosos con extremo distal en vena cava superior y tronco braquicefálico.
Impresión: Leve derrame pleural bilateral asociado a atelectasias basales.